Informe de TC de tórax
Descripción de hallazgos: Examen técnicamente adecuado, con buena opacificación de la arteria pulmonar y sus ramas. No se observa defectos de llenado en el árbol arterial pulmonar compatibles con trombos. Tronco de la arteria pulmonar de calibre conservado, mide 29 mm. Cámaras cardíacas de tamaño conservado, con relación VD/VI menor a 1. No se observa derrame pericárdico. Catéter venoso central yugular derecho con extremo distal en aurícula derecha. No se observan linfonodos mediastínicos aumentados de tamaño. Derrame pleural laminar izquierdo. Vía aérea principal permeable. Tubo endotraqueal con extremo distal a 31 mm de la carina. Atelectasias en las bases pulmonares. No se observa focos de condensación ni nódulos sospechosos. No se observa lesiones óseas destructivas en el esqueleto torácico. Leve a moderada ascitis.
Impresión diagnóstica: Sin evidencia de tromboembolismo pulmonar. Derrame pleural laminar izquierdo. Ascitis leve a moderada.